Informe de TC de tórax

Hallazgos:
Árbol traqueo-bronquial principal permeable. No se observa imágenes de condensación ni nódulos sospechosos. Superficies pleurales y pericardio sin alteraciones. Corazón de tamaño normal. Grandes vasos mediastínicos de trayecto y calibre normales. Presencia de escaso tejido tímico en mediastino anterior, con aspecto de hiperplasia. No se observa linfonodos mediastínicos aumentados de tamaño. Esqueleto torácico sin lesiones traumáticas ni infiltrativas evidentes. Tiroides heterogénea, levemente aumentada de tamaño, con un nódulo en el lóbulo derecho de 11 mm.

Impresión diagnóstica:
Bocio leve y nódulo tiroideo derecho. Resto de examen sin hallazgos patológicos.